Tomografía computada de tórax
Hallazgos: Arbol traqueobronquial principal permeable. Signos tomográficos de lobectomía inferior derecha, con menor calibre del bronquio intermedio distal, asociado a la presencia de material quirúrgico Moderado enfisema centrolobulillar y paraseptal, de predominio hacia los ápices, con presencia de algunas bulas en relación a ambos ápices y segmento medio e inferior del campo pulmonar izquierdo. Presencia de bandas densas en ambos segmentos inferiores, asociándose a la presencia material quirúrgico de sutura en relación al segmento posterior del LII Se comparan los nódulos pulmonares descritos en examen previo, los cuales impresionan sin cambios en su tamaño respecto a examen de Febrero de 2015, ninguno de ellos mayores a 4 mm. Tampoco se evidencia aparición de nuevos nódulos intraparenquimatosos. Cavidad pleural y pericardio sin alteraciones. Corazón de tamaño normal. El tronco de la arteria pulmonar mide 24 mm, la raíz de la Aorta mide 38 mm. Presencia de placas ateromatosas en relación al cayado aórtico y arterias coronarias, algunas de ellas calcificadas. Stent en la DA y CX. Catéter de quimioterapia de ubicación pectoral derecha con su extremo distal en tronco venoso braquiocefálico ipsilateral.
Impresión: Control de nódulos pulmonares bilaterales, inespecíficos, sin cambios respecto a exámenes previos. Enfisema moderado. Signos de lobectomia inferior derecha. Ateromatosis aórtica y de vasos coronarios.